INFORME DE TC DE TÓRAX
DESCRIPCIÓN DE HALLAZGOS: Árbol traqueo-bronquial principal permeable. La arquitectura pulmonar se observa conservada. Opacidades en vidrio esmerilado de distribución peribroncovascular, parcheadas bilaterales, de mayor magnitud en lóbulo superior derecho. No se identifican imágenes de condensación ni nódulos mayores de 4 mm. Superficies pleurales y pericardio sin alteraciones. Corazón de tamaño normal. Grandes vasos mediastínicos de trayecto y calibre normales. No se observan linfonodos mediastínicos aumentados de tamaño. Esqueleto torácico sin lesiones.
IMPRESIÓN DIAGNÓSTICA: Alteración pulmonar multifocal con vidrio esmerilado como hallazgo predominante, en el contexto clínico es compatible con hemorragia alveolar, como principal diagnóstico diferencial plantea infección por germen oportunista.